TC de tórax

Hallazgos:
Adecuado contraste de la arteria pulmonar y sus ramas, no se identifica trombos. Tronco de la arteria pulmonar de calibre normal, mide 28 mm. Corazón de leve aumento de tamaño del VI. No se observa derrame pericárdico. Aorta permeable y de calibre normal. Derrame pleural bilateral leve, mayor a derecha. No se observan adenopatías. Leve aumento difuso de tamaño de la glándula tiroides. Vía aérea principal permeable. No se observa focos de condensación ni nódulos. Atelectasia parcial de los segmentos basales de los lóbulos inferiores. Sin lesiones óseas de carácter agresivo.

Impresión diagnóstica:
Sin evidencias de tromboembolismo pulmonar. Leve derrame pleural bilateral, mayor a derecha. Discreta dilatación ventricular izquierda. Bocio difuso.